Informe de TC de tórax
Descripción de hallazgos: Árbol traqueo-bronquial principal permeable. No se observa focos de condensación ni nódulos sospechosos. No se observa engrosamiento ni derrame pleural o neumotórax. Corazón de tamaño normal, con prominencia de las cámaras derechas. No se observa engrosamiento ni derrame pericárdico. Grandes vasos mediastínicos de trayecto y calibre conservados. No se observan adenopatías hiliares ni mediastínicas. Esqueleto torácico sin evidencia lesión ósea.
Impresión: Prominencia de las cámaras cardíacas derechas. Resto del estudio sin hallazgos patológicos.